Tomografía computada de tórax

Hallazgos:
Examen técnicamente adecuado, con buena opacificación de la arteria pulmonar y sus ramas. No se observan defectos de llene en el árbol arterial pulmonar compatibles con trombos. Tronco de la arteria pulmonar de 26 mm de diámetro. Cámaras cardiacas de tamaño conservado, con relación VD/VI < 1. Grandes vasos mediastínicos sin alteraciones. No se observan linfonodos mediastínicos aumentados de tamaño. Superficies pleurales y pericardio sin alteraciones. Árbol traqueo-bronquial principal permeable. Múltiples focos de condensación y de vidrio esmerilado parcheados, de distribución periférica y peribroncovascular, bilaterales, en todos los lóbulos, que comprometen menos del 50% de parénquima pulmonar. Cambios degenerativos a nivel de la columna dorsal.

Impresión diagnóstica:
Examen sin evidencias de tromboembolismo pulmonar. Hallazgos compatibles con patrón típico de neumonía por COVID-19.